Hallazgos:
Vía aérea principal permeable. Cambios post quirúrgicos en el lóbulo superior derecho y medio. No se identifica nódulos residuales en el pulmón derecho. Nódulo sólido de 4 mm de diámetro en el lóbulo inferior izquierdo (imagen 207), sin cambios con respecto a examen previo. En el pulmón izquierdo observado otros pequeños nódulos poligonales de la adosados a 2 Hz pleural con aspecto linfonodo pulmonares, que sin cambios. Enfisema paraseptal apical izquierdo. Corazón de tamaño normal. Pericardio fino. Todo